TC de tórax

Descripción de hallazgos:
Corazón de tamaño normal. No se observa derrame pericárdico. Leve dilatación de la aorta ascendente, mide 42 mm de diámetro transverso. Ateromatosis aortocoronaria y de troncos supraaórticos. No se observan signos de disección. Dilatación del tronco de la arteria pulmonar, mide 36 mm de diámetro transverso. Estudio realizado con fase angiografica para evaluación de aorta torácica por lo que la opacificación de la arteria pulmonar y sus ramas se encuentra disminuida lo que impide su correcta evaluación. En estas condiciones se observa aparente defecto de llene en rama subsegmentaria para el segmento basal lateral del LID, más evidente en fase portal. Linfonodos mediastínicos de tamaño normal. Superficies pleurales lisas. No se observa derrame pleural. Vía aérea principal permeable. No se observan focos de condensación. Algunas atelectasias subsegmentarias bibasales. Nódulo de 5 mm en el segmento basal posterior del lóbulo inferior izquierdo. Esqueleto torácico sin lesiones destructivas. Esteatosis hepática. Cicatrices renales derechas.

Impresión diagnóstica:
Aparente defecto de llene en rama subsegmentaria de arteria pulmonar para el segmento basal lateral del LID que podría corresponder a un TEP. Leve dilatación de la aorta ascendente, sin imágenes sugerentes de disección.. Ateromatosis aortocoronaria y de troncos supraaórticos. Dilatación del tronco arterial pulmonar, lo cual sugiere hipertensión pulmonar. Pequeño nódulo basal izquierdo, de naturaleza indeterminada. Esteatosis hepática. Cicatrices renales derechas.